INFORME DE TC DE TÓRAX
HALLAZGOS: Árbol tráqueo-bronquial principal permeable. Pequeño divertículo traqueal, de 5 mm. Grandes vasos mediastínicos de trayecto y calibre normal. Pulmones bien insuflados, sin sombras de condensación. Nódulo pulmonar en vidrio esmerilado, de 5 mm, en el segmento apical del lóbulo superior derecho. Nódulo pulmonar de 6 mm, en el segmento apical del lóbulo superior derecho asociado a la presencia de pequeñas bandas lineales de aspecto secuelar. No se observa derrame pleural. No se observa linfonodos mediastínicos aumentados de tamaño. Corazón de tamaño normal. Lesión lítica en el cuerpo vertebral de T8, levemente expansiva, con leve disminución de la altura del cuerpo vertebral.
IMPRESIÓN DIAGNÓSTICA: Nódulos pulmonares derechos, de naturaleza indeterminada. Se sugiere controlar. Lesión lítica ósea del cuerpo vertebral de T8 que se sugiere caracterizar de mejor manera con RM de columna dorsal.